TC de tórax
Descripción de hallazgos: Tráquea permeable. La masa neoplásica del lóbulo superior izquierdo ha disminuido levemente de tamaño en la porción periférica, por mayor componente atelectásico, persistiendo su extensión al mediastino y el compromiso de las estructuras broncovasculares de dicho lóbulo y de la región central del lóbulo inferior. Ha aumentado de cuantía el derrame pleural izquierdo, especialmente en el lóbulo superior, donde se observa loculado. Opacidad nodular alargada en el segmento apical del lóbulo superior derecho y algunos nódulos pulmonares bilaterales sin cambios significativos. En el lóbulo inferior izquierdo los nódulos sólidos no muestran variación, mientras que los que se encontraban cavitados actualmente corresponden a opacidades nodulares en vidrio esmerilado. Extenso enfisema pulmonar bilateral. Aorta y tronco de la arteria pulmonar permeables y de calibre conservado. Corazón de tamaño normal. No se observa derrame pericárdico. Linfonodos mediastínicos prevasculares, paratraqueales superiores e inferiores izquierdos, supraclaviculares izquierdos sin cambios significativos.
Impresión: Control de neoplasia pulmonar izquierda, con leve disminución del tamaño y aumento de su componente atelectásico, según lo descrito. Derrame pleural izquierdo con signos de loculación. Adenopatías mediastínicas sin cambios significativos. Nódulos pulmonares bilaterales compatibles con implantes secundarios.